HALLAZGOS: Examen técnicamente adecuado, con buena opacificación de la arteria pulmonar y sus ramas. Defectos de llene en el árbol arterial pulmonar compatibles con trombos en arterias segmentarias para el segmento medial del lóbulo medio y el segmento basal anterior derecho. Tronco de la arteria pulmonar de 27 mm de diámetro. Cámaras cardiacas de tamaño conservado, con relación VD/VI < 1. Grandes vasos mediastínicos sin alteraciones. No se observan linfonodos mediastínicos aumentados de tamaño. Árbol traqueo-bronquial principal permeable. Pulmones adecuadamente insuflados, sin imágenes de condensación ni nódulos. Tenues densidades lineales bi basales, de aspecto atelectásico. Pequeño nódulo hipodenso tiroideo derecho
IMPRESIÓN: Tromboembolismo pulmonar segmentario derecho, sin evidencias de sobrecarga ventricular.